HALLAZGOS:
Vía aérea central permeable. Atelectasia parcial de los lóbulos inferiores. Bandas parenquimatosas densas y signos de disminución de volumen del lóbulo superior derecho. Derrame pleural moderado a derecha y leve a izquierda. No se observa neumotórax. Grandes vasos mediastínicos de calibre conservado, con alguna placa de ateroma parcialmente calcificadas parietales aórticas y en troncos supraaórticos, los que se encuentran elongados. Corazón de tamaño normal. Linfonodos paracardíacos derechos de 7 mm y algunos linfonodos mediastínicos paratraqueales superiores e inferiores bilaterales y prevasculares de hasta 8 mm. Imágenes nodulares hipodensas tiroideas bilaterales, la mayor de 8 mm a izquierda.

IMPRESIÓN DIAGNÓSTICA:
Atelectasia parcial del lóbulo superior derecho. Derrame pleural bilateral mayor a derecha asociado a atelectasia parcial de los lóbulos inferiores. Ateromatosis cálcica aórtica, de troncos supraaórticos y arterias coronarias. Linfonodos mediastínicos levemente aumentados de tamaño.